TOMOGRAFÍA COMPUTADA DE TÓRAX
HALLAZGOS: Árbol traqueo-bronquial principal permeable. Pulmones adecuadamente insuflados, sin imágenes de condensación ni nódulos sospechosos. Pequeño nódulo menor de 3 mm calcificado en segmento anterior del LID, benigno. Superficies pleurales y pericardio sin alteraciones. Corazón de tamaño normal. Grandes vasos mediastínicos de trayecto y calibre normales. Linfonodos mediastínicos menores de 10 mm, algunos subcarinales parcialmente calcificados. Secuela de fractura del tercer arco costal anterior. No se observa lesiones óseas infiltrativas evidentes.
IMPRESIÓN: Examen sin evidencias de diseminación del primario conocido.